Informe de TC de tórax

Hallazgos:
Examen técnicamente adecuado, con buena opacificación de la arteria pulmonar, aorta torácica y sus ramas. No se observan defectos de llene en el árbol arterial pulmonar compatibles con trombos ni extravasación activa de medio de contraste en fase arterial. Tronco de la arteria pulmonar de 23 mm de diámetro. Aorta ascendente mide 22mm y su porción descendente mide 21mm. Cámaras cardiacas de tamaño conservado, con relación VD/VI < 1. Grandes vasos mediastínicos sin alteraciones. No se observan linfonodos mediastínicos aumentados de tamaño. Superficies pleurales y pericardio sin alteraciones. Árbol traqueo-bronquial principal permeable. Minima cantidad de secreción mucosa en el aspecto posterior del bronquio intermedio derecho, sin obstruir el lumen. Pulmones moderadamente insuflados, con pequeña banda atelectásica en segmento basal anteromedial izquierdo. Tenue pacidad en vidrio esmerilado, mal definida, en segmento anterior de lóbulo superior derecho, inespecífica. Nódulo pulmonar de 3mm en segmento apical de LSD Tubo endotraqueal con extremo distal a 8 mm de carina. Sonda enteral acodada en esófago distal, con extremo distal en esófago cervical, a la altura de C3. Esqueleto torácico sin lesiones.

Impresión:
Examen negativo para TEP. Opacidad focal en segmento anterior de LSD, inespecífico. Pequeño nódulo pulmonar en lóbulo superior derecho, de naturaleza indeterminada.